Tomografía computada de tórax
Hallazgos: Arbol traqueobronquial principal permeable. Compromiso pulmonar difuso caracterizado por aumento de la densidad en “vidrio esmerilado”, bilateral y simétrico con un mayor grado de compromiso periférico en ambos lóbulos superiores. Se asocia a algunos nódulos de distribución centrolobulillar, cuyo diámetro es inferior a 10 mm, presente en ambos lóbulos superiores. No observo masas pulmonares. No observo derrame pleural. En el mediastino se observa algunos linfonodos en ubicación paratraqueal inferior y subcarinal aumentados en número, si bien ninguno de ellos supera los 10 mm de diámetro. No observo derrame perircárdico. Aorta torácica de calibre normal. Arteria pulmonar con un calibre de 2.7 cm en el tronco y es permeable al igual que sus ramas principales. No observo signos de crecimiento de cavidades cardíacas.
Impresión: Los hallazgos son concordantes con neumonia por germen oportunista, considerar como primera posibilidad neumonia por Pneumocystis Jirovecii.